Tomografía computada de tórax
Hallazgos: Tráquea y bronquios permeables. Nódulos pulmonares bilaterales sin cambios de morfología ni tamaño al comparar con estudio anterior. No han aparecido otros nódulos. No se observan focos de condensación. No hay derrame pleural. Corazón y grandes vasos sin cambios. Arterio-esclerosis aórtica y de troncos supraaórticos. Vía venosa con extremo en vena cava superior. Lesión infiltrativa cervical inferior izquierda sin cambios de tamaño. Persiste una lesión esclerótica del cuerpo vertebral de C7.
Impresión: Nódulos pulmonares y lesión infiltrativa cervical inferior izquierda sin variaciones. Lesión esclerótica D7 sin variaciones.